TOMOGRAFÍA COMPUTADA DE TÓRAX

DESCRIPCIÓN DE HALLAZGOS:
Adecuada opacificación del tronco de la arteria pulmonar y sus ramas. No se observan defectos de llenado sugerentes de trombos. El tronco de la arteria pulmonar es de diámetro normal. El calibre de las arterias bronquiales se encuentra dentro del rango normal. La relación entre el diámetro del ventrículo derecho y el ventrículo izquierdo es menor a 1. No se observan adenopatías mediastínicas, derrame pericárdico ni derrame pleural. No se observan focos de condensación pulmonar.

IMPRESIÓN:
Examen sin hallazgos patológicos.